Hallazgos:
Examen técnicamente adecuado, con buena opacificación de la arteria pulmonar y sus ramas. No se observan defectos de llene en el árbol arterial pulmonar compatibles con trombos. Tronco de la arteria pulmonar de 28 mm de diámetro. Cámaras cardiacas de tamaño conservado, con relación VD/VI < 1. Calcificaciones en vasos coronarios. Grandes vasos mediastínicos de calibre conservado. Placas de ateroma calcificadas parietales en aorta y troncos supraaórticos. No se observan linfonodos mediastínicos mayores de 10 mm. No se ha agregado derrame pleural ni pericárdico. Árbol traqueo-bronquial principal permeable. Cambios quirúrgicos del pulmón derecho. Nódulos pulmonares apicales derechos ya conocidos, sin cambios. Persisten las opacidades en vidrio esmerilado peribroncovasculares en língula sin cambios significativos. Leve aumento de las opacidades en vidrio esmerilado peribroncovasculares en el lóbulo inferior izquierdo. Imagen de condensación adyacente al muñón bronquial derecho sin variaciones. No se han agregado otras imágenes de condensación. Elementos de artrodesis en columna dorsolumbar.

Impresión:
Examen sin evidencias de tromboembolismo pulmonar. Nódulos pulmonares derechos sin cambios. Pequeños focos de opacidad en vidrio esmerilado en língula y lóbulo inferior izquierdo, estos últimos que han aumentado de tamaño, de aspecto infeccioso inflamatorio. Ateromatosis aortocoronaria y de vasos supraaórticos. Resto sin cambios significativos.